HALLAZGOS: Traque y bronquios permeables, de calibre y grosor conservado. Bula apical derecha de 19 mm. No se observan focos de condensación. Granuloma calcificado en el lóbulo superior izquierdo de 7 mm. Superficies pleurales normales, sin derrame. Grandes vasos de calibre conservado. Arco aórtico a derecha con arteria subclavia izquierda aberrante. Linfonodos mediastínicos de tamaño normal. Corazón de tamaño normal. Pericardio sin alteraciones.
IMPRESIÓN: Examen sin hallazgos sugerentes de neumonia.